Tomografía computada de tórax
Hallazgos: Arteria pulmonar y sus ramas lobares y segmentarias permeables, de calibre y trayecto conservados, sin imágenes intraluminales sugerentes de trombos. Aorta de trayecto y calibre normales. Variante anatomica del tronco venoso braquiocefalico izquierdo que cruza bajo el arco aortico para unirse al tronco venoso braquiocefalico derecho. Cavidades cardíacas de características habituales. Índice VD/VI menor de 1 No observo linfonodos mediastinicos aumentados de tamaño. Tráquea y bronquios principales permeables. Parénquima pulmonar de adecuada transparencia. No se observan condensaciones. Bandas densas de aspecto cicatricial en el segmento posterior del lobulo superior derecho, asociado a bronquiectasias por tracción. No se observa derrame pleural ni neumotorax
Impresión: Exámen sin signos actuales de TEP hasta ramas segmentarias. Pequenas bronquiectasias lobulo superior derecho